Tomografía computada de tórax

Descripción de hallazgos:
Traquea permeable. Extensa masa heterogenea, infiltrativa, con densidad de partes blandas, que compromete casi la totalidad del lóbulo superior derecho, respetando parte del segmento posterior, asociado a atelectasia del lóbulo. En control previo estaba limitada al segmento anterior y actualmente infiltra el mediastino con obstrucción parcial del bronquio del lóbulo superior y arteria pulmonar derecha, impide el retorno de la vena pulmonar superior ipsilateral. Los nódulos pulmonares bilaterales han aumentado de tamaño, el mayor de 13 mm, en segmento apico posterior del lóbulo superior izquierdo. Extenso derrame pleural derecho ausente en estudio previo, con engrosamientos nodulares pleurales. Tronco de la arteria pulmonar de 27 mm, Aorta ascendente de 30 mm y aorta descendente de 23 mm. Persisten conglomerados de adenopatias mediastinicas y supraclaviculares de mayor tamaño. Corazón de tamaño normal. Persiste derrame pericárdico. Lesión lítica del cuerpo vertebral de T4 con imagen de partes blandas asociado que se extiende al canal raquideo.

Impresión:
Progresión de neoplasia metastásica, caracterizada por aumento de tamaño de la masa hiliar, mediastínica con compromiso de vasos pulmonares y bronquios derechos. Aumento de tamaño de adenopatías mediastínicas y supraclaviculares. Aumento de tamaño de nódulos pulmonares. Derrame pleural derecho neoplásico. Derrame pericárdico. Lesión lítica metastásica en cuerpo vertebral de T4